Informe de TC de tórax
Descripción de hallazgos: Pulmones con disminución de volumen, con opacidades reticulares intralobulillares perifericas subpleurales corticales con afectación de todos los lobulos, con un claro gradiente apico-basal de mayor magnitud con respecto a examen previo, asociado a bronquiectasias de tracción. Formaciones quísticas basales perifericas constituyendo panal de abejas de leve mayor cuantía, con respecto a examen anterior. Árbol tráqueo-bronquial principal permeable. Grandes vasos mediastínicos de trayecto y calibre normal. Calcificaciones parietales en cayado aortico. No se observa derrame pleural ni derrame pericardico. Linfonodo mediastínicos sin variación. Corazón de tamaño normal. Esteatosis hepática
Impresión: Hallazgos descritos compatibles con enfermedad pulmonar difusa con características de UIP, con evidencias de progresión con respecto a examen anterior.